TOMOGRAFÍA COMPUTADA DE TÓRAX

ANTECEDENTES CLÍNICOS:
Colangiocarcinoma.

HALLAZGOS:
Tráquea y bronquios principales permeables. Estructuras vasculares mediastínicas de trayecto y calibre normales. No se observa linfonodos mediastínicos aumentado de tamaño. Corazón de tamaño normal. Pericardio fino. Nódulo periférico de 4 m de diámetro en el segmento lingular inferior, con aspecto de linfonodo intrapulmonar (imagen 158). Superficie pleural lisa.

IMPRESIÓN:
Sin evidencia de diseminación intratorácica de su enfermedad de base. Pequeño nódulo con características de linfonodo intra pulmonar en el segmento lingular inferior.